Descripción de hallazgos: Aorta torácica de calibre y trayecto conservados en todos sus segmentos. No se observa placas de ateroma. Medidas de la aorta: Segmento Medida (mm) Anillo valvular aórtico 26 x 19 Porción sinusal 33 x 29 x 29 Unión sino-tubular 27 x 27 Aorta ascendente proximal 30 x 30 Aorta ascendente distal 27 x 28 Arco aórtico transverso 23 x 21 Arco aórtico distal 25 x 24 Istmo 22 x 22 Aorta descendente 20 x 21 Tronco de la arteria pulmonar de 24 mm de diámetro. Corazón de tamaño normal. Linfonodos mediastínicos de tamaño normal. Superficies pleurales y pericardio sin alteraciones. Árbol traqueo-bronquial principal permeable. No se observa focos de condensación ni nódulos sospechosos. Atelectasias subsegmentarias en lóbulos inferiores. Esqueleto torácico sin lesiones. Pequeñas hernias diafragmáticas anterior y posterior derechas con contenido adiposo.
Impresión: AngioTC de aorta torácica dentro de límites normales.